TOMOGRAFÍA COMPUTADA DE TÓRAX
HALLAZGOS: Vía aérea principal permeable, con tubo traqueal a 30 mm de la carina. Hemidiafragma derecho descendido. Atelectasia de gran parte de los lóbulos inferiores, especialmente a izquierda y de la língula. No se observa neumotórax. Derrame pleural laminar bilateral. Vasos del mediastino y corazón sin cambios. Catéter yugular derecho con extremo distal en aurícula derecha. Tras la administración de contraste por vía oral no se observa signos de infiltración de éste al mediastino. Se ha resuelto el neumomediastino y el enfisema de partes blandas cervical. Esqueleto torácico sin lesiones destructivas.
IMPRESIÓN: Atelectasias bibasales.